TC de tórax
Hallazgos: Árbol tráqueo-bronquial principal permeable. No se observa imágenes de condensación ni nódulos sospechosos. Superficies pleurales y pericardio sin alteraciones. No se observa derrame. Corazón de tamaño normal. Grandes vasos mediastínicos de calibre y trayecto conservados. No se observa adenopatías mediastínicas, supraclaviculares ni axilares. No se observa lesiones destructivas en esqueleto torácico.
Impresión diagnóstica: Examen sin hallazgos de significado patológico.